Descripción de hallazgos: Estudio con adecuada opacidad de las arterias pulmonares y sus ramas segmentarias, donde no se aprecian defectos de llene que sugieran trombos. Árbol tráqueo bronquial principal permeable. Han aparecido focos de relleno alveolar peribroncovasculares bilaterales de distribución difusa. Atelectasia del lóbulo inferior derecho. No se observan nódulos sospechosos. Persiste moderado derrame pleural bilateral, mayor a derecha, sin variaciones significativas. Corazón de tamaño normal. Pericardio sin alteraciones. Tronco arterial pulmonar de calibre normal. La aorta ascendente, mide 33 mm. Pequeña adenopatía paracardíaca derecha de 7 mm, sin cambios. No se observa otros linfonodos mediastínicos mayores a 10 mm. Esqueleto torácico sin lesiones óseas traumáticas ni destructivas. Vía venosa central subclavia izquierda con extremo distal en vena cava superior. Sonda enteral con su extremo distal infradiafragmático.
Impresión diagnóstica: Los hallazgos descritos a nivel del parénquima pulmonar pueden estar en contexto de cuadro inflamatorio-infeccioso como primera posibilidad, dentro de los posibles diagnósticos diferenciales. Atelectasia del lóbulo inferior derecha. Moderado derrame pleural bilateral, mayor a derecha. Examen sin evidencia de tromboembolismo pulmonar.